Tomografía computada de tórax

Hallazgos:
Árbol tráqueo-bronquial principal permeable. Pulmones bien insuflados, sin imágenes de condensación ni nódulos mayores de 4 mm. Enfermedad pulmonar difusa caracterizada por atenuación en vidrio esmerilado, asociado a líneas irregulares y bronquiectasias por tracción, de distribución cortical basal. No se identifica panalización. No se observa derrame pleural. No se observa linfonodos mediastínicos aumentados de tamaño. Linfonodos calcificados de hasta 8 mm. Grandes vasos mediastínicos de trayecto y calibre normal. Placas ateromatosas cálcicas de cayado de la aorta. Corazón de tamaño normal. Dilatación y contenido en esófago toráxico, que puede reflejar trastorno motor. Incidentalmente se identifica dilatación de la vía biliar intra y extrahepática, mide 11 mm en colédoco. Bocio nodular.

Impresión:
Signos de enfermedad pulmonar intersticial difusa, no UIP, que pudiera corresponder a neumonía por hipersensibilidad o NSIP. Dilatación esofagica. Bocio.